Hallazgos: Árbol tráqueo-bronquial principal permeable. Grandes vasos mediastínicos de trayecto y calibre normal. No se identifican focos de condensación ni nódulos. Leve neumotórax y derrame pleural izquierdo laminar loculado, con componente intracisural, asociado a engrosamiento y realce difuso de la pleura visceral y parietal adyacente. No se observa derrame pleural ni neumotórax derecho Bandas atelectasicas basales izquierdas. No se observa linfonodos mediastínicos mayores de 10 mm. Corazón de tamaño normal.
Impresión: Leve neumotórax y derrame pleural izquierdo residual